TC de tórax
Hallazgos: Árbol traqueo-bronquial principal permeable. Atelectasias subsegmentarias basales izquierdas. Opacidades en vidrio esmerilado asociado a discretas bronquiolectasias paravertebrales en el lóbulo inferior derecho en relación a cambios degenerativos de columna dorsal adyacente, sugerentes de cambios fibróticos periosteofiticos. Imagen quística de 13 mm en el lóbulo medio. No se identifican imágenes de condensación ni nódulos sospechosos. Superficies pleurales y pericardio sin alteraciones. Aorta torácica y arteria pulmonar de calibre conservado. Arteria subclavia derecha aberrante como variante. Corazón de tamaño normal. No se observan linfonodos mediastínicos o hiliares aumentados de tamaño. Esqueleto torácico sin lesiones traumáticas ni infiltrativas evidentes.
Impresión: Examen sin hallazgos significativos.